Informe de TC de tórax
Descripción de hallazgos: Volumenes pulmonares conservados. Pequeños nódulos pulmonares calcificados. Nódulo de 2 mm en el segmento anterior del lóbulo superior izquierdo. No se observan masas ni imágenes de condensación. Árbol traqueo bronquial de calibre normal y permeable. No observo adenopatías axilares, hiliares ni mediastínicas. Aorta torácica y tronco supraaórticos permeables y de calibre normal. Arteria pulmonar de calibre normal y permeables. Corazón de tamaño normal, sin derrame pericárdico. Esófago de trayecto y calibre conservado. Nódulo hipodenso de 19 mm en el lóbulo tiroídeo izquierdo. No hay derrame pleural ni neumotórax. Los segmentos visibles de abdomen muestran una gran masa renal con invasión de la vena cava inferior, con adenopatías en el hilio renal y compromiso metastásico esplénico.
Impresión diagnóstica: Pequeño nodulo pulmonar de naturaleza indeterminada en el lobulo superior izquierdo. Nódulo del lóbulo tiroídeo izquierdo que se sugiere estudiar dirigidamente con ecografía.